Informe de TC de tórax
Descripción de hallazgos: Árbol traqueo-bronquial principal permeable. Pulmones adecuadamente insuflados. Opacidades en vidrio esmerilado de distribución periférica en el lóbulo inferior izquierdo. Nódulo pulmonar derecho de 4 mm en el lóbulo medio (imagen 166). Pequeño nódulo subpleural de 3 mm en el lóbulo superior izquierdo (imagen 135), con características de linfonodo típico. Superficies pleurales y pericardio sin alteraciones. Corazón de tamaño normal. Grandes vasos mediastínicos de trayecto y calibre normales. Numerosos linfonodos paratraqueales de diámetro inferior a 10 mm. Linfonodo calcificado perihiliar derecho. Secuelas de fractura del cuarto y quinto arco costal posterior derecho. Cambios degenerativos de la columna dorsal.
Impresión: Opacidades en vidrio esmerilado en el lóbulo inferior izquierdo, que pueden estar en contexto de cuadro inflamatorio infeccioso en evolución. Se sugiere controlar. Pequeño nódulo pulmonar derecho de naturaleza indeterminada.